Informe de TC de tórax

Hallazgos:
Los nódulos visibles en tomografía previa no han variado de tamaño salvo uno del segmento anterior del lóbulo superior izquierdo que medía 3 mm. y actualmente mide 6.4 mm. El otro nódulo que ha variado es uno paracisural en el lóbulo medio que medía aproximadamente 2 mm. y actualmente se ha transformado en una opacidad mal definida en vidrio esmerilado de aproximadamente 1 cm. de diámetro, y que posiblemente corresponde a hemorragia de ese nódulo. No han aparecido nódulos nuevos. El árbol tráqueo bronquial principal se observa permeable. Las estructuras vasculares mediastínicas no presentan alteraciones. No se observa linfonodos mediastínicos aumentados de tamaño. Cámaras cardíacas de tamaño normal.

Impresión diagnóstica:
Nódulos pulmonares subcentrimétricos sin variaciones salvo uno del segmento anterior del lóbulo superior izquierdo y transformación de uno paracisural del lóbulo medio probablemente hemorrágico.